Informe de TC de tórax
Hallazgos: Examen técnicamente adecuado, con buena opacificación de la arteria pulmonar y sus ramas. No se observa defectos de llene en el árbol arterial pulmonar compatibles con trombos. Tronco de la arteria pulmonar de 22 mm de diámetro. Cámaras cardiacas de tamaño conservado, con relación VD/VI < 1. Restantes vasos mediastínicos sin alteraciones. No se observa linfonodos mediastínicos aumentados de tamaño. Superficies pleurales y pericardio sin alteraciones. Árbol traqueo-bronquial principal permeable, con algunas secreciones traqueales. Elevación del hemidiafragma izquierdo. No se identifica imágenes de imágenes de condensación ni nódulos sospechosos, algunas atelectasias subsegmentarias bibasales. Tenues opacidades en vidrio esmerilado parcheadas en los lóbulos inferiores. Esqueleto torácico sin lesiones. Algunos cambios postquirúgicos en relación a los cuerpos vertebrales de C7 y T1, asociado a leve enfisema de partes blandas y aumento de volumen en la región cervical anterior izquierda. Pequeña hernia de Bochdalek izquierda.
Impresión diagnóstica: Examen sin evidencias de tromboembolismo pulmonar. Vidrio esmerilado de los lóbulos inferiores, inespecífico, pudiera ser de origen inflamatorio.